Tomografía computada de tórax

Hallazgos:
Pulmones adecuadamente insuflados. No se identifican focos de condensación ni nódulos de aspecto sospechoso. En el segmento superior del lóbulo inferior izquierdo se identifica un quiste pulmonar de 5 mm. Atelectasia subsegmentaria bibasales por hipoventilación que desaparecen en adquisición en prono. Superficies pleurales y pericardio sin alteraciones. Corazón de tamaño normal. Grandes vasos mediastínicos de trayecto calibre normal. No se observan linfonodos mediastínicos aumentado de tamaño. No se identifican lesiones óseas de aspecto agresivo. En segmentos visibles del abdomen se identifica signos de daño hepático crónico con disminución de volumen de los segmentos posteriores del lóbulo hepático derecho, quistes renales bilaterales de aspecto simple de hasta 41 mm a izquierda, nefrolitiasis bilateral no obstructivas y divertículos de colon no complicados.

Impresión diagnóstica:
Quiste pulmonar de lóbulo inferior izquierdo. Signos de daño hepático crónico con disminución de volumen de los segmentos posteriores. Nefrolitiasis bilateral no obstructiva. Quiste renal de aspecto simple izquierdo. Divertículos de colon no complicados.